TC de tórax

Descripción de hallazgos:
Tráquea y bronquios principales permeables. Persiste engrosamiento pleuroparenquimatoso apical bilateral de similares características en estudio previo.. Disminución de volumen de ambos lóbulos superiores, de similar cuantía. Material de sutura en relación al lóbulo superior derecho. No se han agregado focos de condensación ni nódulos pulmonares mayores de 5 mm. Superficie pericárdica sin alteraciones. No se observa derrame pleural. Corazón y grandes vasos sin cambios significativos. Persiste el aumento de calibre del tronco de la arteria pulmonar, de hasta 31 mm. La relación arteria pulmonar - Aorta es mayor de 1. No se observan linfonodos mediastínicos ni hiliares mayores de 10 mm. Estructura ósea sin lesiones.

Impresión:
Fibroelastosis pleuropulmonar sin variaciones significativas. Signos de hipertensión pulmonar.